TC de tórax

Hallazgos:
Artefacto de movimiento que limita parcialmente la evaluación de las bases pulmonares. Vía aérea central permeable. Cánula de traqueostomía con extremo distal bien posicionado. Escasas secreciones bajo la cánula traqueal. Disminución del volumen pulmonar. Persiste sin cambios significativos el compromiso pulmonar con elementos de fibrosis descrito en estudio previo y que se caracteriza por la presencia de algunas opacidades en vidrio esmerilado peribroncovascular en relación a las abundantes bronquiectasias por tracción en todos los lóbulos. Las numerosas bronquiolectasias por tracción, de distribución predominante basal y lateral, también se mantienen similares. No se identifica derrame pleural ni pericárdico. Grandes vasos mediastínicos de calibre normal. Catéter epicutáneo derecho con extremo distal en aurícula derecha. Corazón de tamaño normal. Adenopatías en mediastino e hiliares bilaterales sin cambios. Sonda enteral avanzada al abdomen.

Impresión:
Control de neumonía multifocal COVID 19, con estabilidad del compromiso pulmonar caracterizado por extensos elementos de fibrosis pulmonar. Se sugiere controlar su evolución. Adenopatías hiliares y mediastínicas sin cambios. Resto del estudio sin nuevos hallazgos.